TC DE TÓRAX

HALLAZGOS:
Traque y bronquios fuentes de calibre normal, permeables. No se identifican linfonodos mediastínicos, hiliares ni axilares mayores de 10 mm. Corazón de tamaño normal. Grandes vasos mediastínicos, sin alteraciones. Volúmenes pulmonares de aspecto conservado. Pequeños nódulos pulmonares calcificados bilaterales, no mayores de 4 mm. El resto del parénquima pulmonar no presenta otros hallazgos relevantes que consignar. No hay signos de derrame pleural. Incidentalmente en cortes tomográficos de abdomen superior, se observa en el domo hepático, segmento VIII, masa sólida de comportamiento hipovascular con respecto al parénquima vecino, el cual exhibe una finas calcificaciones periféricas en su espesor; mide 5 X 4 cm en sus ejes axiales. No se observan lesiones óseas.

IMPRESIÓN:
Examen sin evidencias de diseminación macroscópica intratorácica, de neoplasia primaria conocida. Lesión focal hepática sugerente de implante de localización secundaria.